Hallazgos: Árbol traqueo bronquial principal permeable. Bronquiectasias cilíndricas de lóbulo medio, língula y lóbulos inferiores. No se observa focos de condensación. Nódulos pulmonares sólidos menores de 3mm (imagen 128, 133, 183) en el lóbulo medio y otro sólido de 4mm (imagen 157) en el segmento superior del lóbulo inferior derecho. Otro subpleural en el segmento superior del lóbulo inferior izquierdo (Imagen 133). Opacidades reticulares subpleurales en la base pulmonar derecha, asociado a algunas bronquiectasias y bronquioloectasias por tracción, en relación a osteofito prominente vertebral. Superficie pleural y pericárdica sin alteraciones. Vasos mediastínicos de trayecto conservado. Corazón de tamaño normal. Calcificaciones en arterias coronarias. No se observa linfonodos mediastínicos o hiliares aumentados de tamaño. Esqueleto óseo sin lesiones de aspecto traumático ni sustitutivo. Calcificación gruesa en el lóbulo tiroideo derecho.
Impresión: Pequeños nódulos pulmonares bilaterales de naturaleza indeterminada. Escasas bronquiectasias bilaterales. Ateromatosis coronaria.